Informe de TC de tórax

Descripción de hallazgos:
Árbol tráqueo-bronquial principal permeable. Pulmones sin imágenes de condensación. Bandas atelectásicas en el lóbulo inferior derecho, en relación a ascenso gástrico. Pequeños nodulos pulmonares menores de 3 mm, sin cambios. No se observa derrame pleural. No se observa linfonodos mediastínicos aumentados de tamaño. Grandes vasos mediastínicos de trayecto y calibre normal. La aorta ascendente mide 29 mm, la descendente mide 19 mm y el tronco de la arteria pulmonar mide 22 mm. Corazón de tamaño normal. Esófago dilatado en su segmento proximal, mide 20 mm, con nivel hidroaéreo, a nivel de la carina y posterior a ésta se identifica anastomosis esófago- gástrica, sin evidencias de colecciones de nódulos en relación a ésta. Se observa ascenso gástrico y de primera porción del duodeno a través del hemitórax derecha en su porción posterior. Además se visualiza ascenso del colon hasta el nivel de la carina.

Impresión:
Control de Ca de esófago operado, con ascenso gástrico y esófago-gastro anastomosis, sin evidencias de complicación. Ascenso de colon. Pequeños nodulos pulmonares estables en tamaño.